INFORME DE TC DE TÓRAX
HALLAZGOS: Artefacto de movimiento respiratorio y cardíaco. Vía aérea principal permeable. No se observa focos de condensación ni nódulos pulmonares mayores de 4 mm. Leve enfisema paraseptal y centrolobulillar en lóbulos superiores. Grandes vasos mediastínicos permeables y de calibre conservado, con algunas placas de ateroma de predominio hipodenso aórticas. Corazón de tamaño normal. Linfonodos mediastínicos de tamaño normal, algunos calcificados en la región hiliar derecha. Esqueleto torácico sin lesiones destructivas.
IMPRESIÓN: Leve enfisema pulmonar. Ateromatosis aórtica.